Informe de TC de tórax
Antecedentes clínicos: Neoplasia de colon. Control. Se compara con tomografía del 18 de junio de 2019.
Hallazgos: Vía aérea permeable. Tenue enfisema pulmonar de predominio centrolobulillar bilateral mayor en las regiones superiores. Ha aumentado de tamaño la condensación del lóbulo superior izquierdo con extensión al inferior, asociada a algunas a las imágenes dilatación bronquial y calcificaciones similares al estudio anterior. La condensación contacta ampliamente con el mediastino y también con la pared torácica, sin signos sugerentes de invasión. Los vasos pulmonares relacionados tienen un calibre conservado. Un bronquio del segmento posterior y otro del superior se observan disminuidos de calibre. En el resto del parénquima no se observan nódulos u otros focos de condensación. No se observa derrame pleural. Aorta de trayecto y calibre conservado. Placas de ateroma la pared aórtica y arterias coronarias. Arteria pulmonar de calibre conservado. Corazón normal. Linfonodos mediastínicos de tamaño normal. Estructura ósea sin lesiones destructivas o infiltrativas.
Impresión: Aumento de tamaño de la condensación del lóbulo superior izquierdo. El diagnóstico diferencial es una TBC activa y enfermedad neoplásica en relación a una lesión cicatricial. Se sugiere estudio dirigido.